Informe de TC de tórax

Hallazgos:
Aorta torácica permeable y de calibre normal, no se observa flap de disección ni hematoma intramural. Troncos supraaórticos permeables, sin zonas de estenosis ni placas ateromatosas significativas en sus porciones valorables, se observa pequeñas calcificaciones en el tronco arterial braquiocefálico derecho y calcificación difusa de las principales ramas viscerales abdominales visibles y de arterias medianas de la pared torácica. Corazón de tamaño aumentado, con leve dilatación de las cámaras derechas. El tronco arterial pulmonar mide 33 mm, permeable, así como sus ramas principales. No se observaron adenopatías ni derrame pleural. Catéter central derecho con extremo distal en aurícula derecha. Disminución de calibre de las venas yugular interna y braquiocefálica derechas, posiblemente secuelas de trombosis. Vía aérea principal permeable. No se observa focos de condensación ni nódulos pulmonares de carácter sospechoso. Sin lesiones óseas de carácter agresivo. Pequeñas calcificaciones en las partes blandas adyacentes al hombro derecho. Acuñamiento del cuerpo vertebral T12. Ginecomastia bilateral.

Impresión diagnóstica:
Enfermedad ateromatosa difusa de vasos medianos abdominales y de la pared torácica. Signos tomográficos de hipertensión pulmonar. Acuñamiento vertebral dorsal inferior.